Tomografía computada de tórax
Hallazgos: Tráquea y bronquios centrales permeables, tubo traqueal con su extremo distal a aproximadamente 4,3 cm de la carina. No observo bronquiectasias ni lesiones endoluminales. Pulmones poco expandidos, focos de consolidación parcheados en ambos lóbulos superiores, mayor a derecha, lóbulo medio e inferior derecho. También hay algunas áreas parcheadas de aumento de la densidad del parénquima en vidrio esmerilado. Múltiples nódulos pulmonares bien delimitados, algunos parcialmente calcificados en ambos lóbulos superiores. No observo lesiones pulmonares cavitadas. La aorta torácica tiene abundante calcificación al igual que las arterias coronarias. Corazón de tamaño normal. Hay derrame pleural bilateral en moderada cuantía. Aumento difuso de la densidad del tejido adiposo subcutáneo y mediastínico. Calcificaciones coronarias abundantes. Vía venosa izquierda con extremo distal a nivel del tronco venoso izquierdo.
Impresión: Compromiso pulmonar difuso, con patrón de relleno alveolar multifocal, de más probable origen infeccioso. Hay nódulos pulmonares múltiples, algunos calcificados, lo que sugiere se tratan de granulomas. Derrame pleural bilateral. Significativa ateromatosis aorto-coronaria.